Descripción de hallazgos:
Árbol traquobronquial principal permeable. No se identifica foco de condensación. No se identifican nódulos sospechosos mayores de 4 mm. Superficies pleurales y pericardio sin alteraciones. Corazón de tamaño normal. Grandes vasos mediastinicos de calibre y trayecto habituales. Presencia de tejido tímico en mediastino anterior. No se observan linfonodos mediastínicos aumentados de tamaño. Esqueleto torácico sin lesiones infiltrativas.

Impresión:
Examen sin evidencias de diseminación torácica de primario conocido.